Informe de TC de tórax
Descripción de hallazgos: Árbol traqueo bronquial principal permeable. No se observan focos de condensación. Finas bandas parenquimatosas de aspecto atelectásico en língula y lóbulo inferior izquierdo. Opacidad nodular en el segmento basal posterior del lóbulo inferior izquierdo de 9 mm. Nódulo en el segmento basal anterior del lóbulo inferior derecho de 8 mm, con imagen aérea central que puede corresponder a broncograma o cavitación. Nódulo de 6 mm en el segmento apico posterior del lóbulo superior izquierdo. Nódulo de 4 mm en el segmento anterior del LSD y otros pequeños nódulos menores de 4 mm en el mismo lóbulo. No se observa derrame pleural ni neumotórax. Grandes vasos mediastínicos de trayecto y calibre normales. Corazón de tamaño normal. No se observa derrame pericárdico. No se observa linfonodos mediastínicos aumentados de tamaño. Esqueleto torácico sin lesiones.
Impresión: Nódulos pulmonares bilaterales de naturaleza indeterminada, uno de ellos con imagen sugerente de broncograma o cavitación central. Bandas atelectásicas en língula y lóbulo inferior izquierdo.